TOMOGRAFÍA COMPUTADA DE TÓRAX
HALLAZGOS: Aorta torácica de calibre y trayecto conservados en todos sus segmentos. Placas ateromatosas parietales en el arco y aorta descendente, no significativas. Tronco de la arteria pulmonar de 23 mm de diámetro. No se observan defectos de llene categóricos en el árbol arterial pulmonar compatibles con trombos. Corazón de tamaño normal. Linfonodos mediastínicos de tamaño normal. Superficies pleurales y pericardio sin alteraciones. Árbol traqueo-bronquial principal permeable. Pulmones adecuadamente insuflados, sin imágenes de condensación ni nódulos. Esqueleto torácico sin lesiones.
IMPRESIÓN DIAGNÓSTICA: Examen sin evidencias de patología aortica aguda. Ateromatosis aortica.